Tomografía computada de tórax
Hallazgos: Aorta de calibre normal, sin imágenes de disección ni aneurismas. Placas de ateroma calcificadas en arco aórtico y aorta descendente. Arterias pulmonares, permeables, sin imágenes endoluminales sugerentes de trombos. Relación de cámaras ventriculares derecha e izquierda menor a 1. Extenso derrame pericárdico, con atelectasia pasiva del lóbulo medio y língula. Árbol tráqueo-bronquial principal permeable. No se observa neumotórax. Mínimo derrame pleural derecho. No se observa linfonodos mediastínicos aumentados de tamaño. Linfonodos calcificados hiliares derechos y subcarinales.
Impresión: Extenso derrame pericárdico. Derrame pleural laminar derecho.